INFORME DE TC DE TÓRAX
HALLAZGOS: Árbol traqueo-bronquial principal permeable. No se observa focos de condensación. Nódulos sólidos en el segmento apicoposterior del lóbulo superior izquierdo de 4 mm (imagen 32), con calcificación puntiforme central, benigno y en el segmento basal lateral del lóbulo inferior izquierdo de 4 mm (imagen165), sin cambios respecto a estudio previo. No han aparecido otros nódulos. Superficies pleurales y del pericardio sin alteraciones. Corazón tamaño normal. Calcificaciones en el plano valvular aórtico. Grandes vasos mediastínicos de calibre conservado. Placas aórticas de ateroma calcificadas. Menor calibre de las venas yugular interna y braquiocefálica izquierdas, posiblemente por secuelas de trombosis. No se observa linfonodos mediastínicos mayores de 10 mm. En el esqueleto torácico no se observa lesiones traumáticas ni destructivas. Cambios degenerativos dorsolumbares. Nódulo tiroideo izquierdo de 16 mm en su eje mayor sin cambios significativos. Reservorio de quimioterapia pectoral derecho, con catéter con extremo en vena cava superior y catéter central izquierdo sin reservorio con extremo distal también en vena cava superior.
IMPRESIÓN DIAGNÓSTICA: Pequeño nódulo en el lóbulo inferior izquierdo, estable. Nódulo tiroideo izquierdo, sin cambios. Ateromatosis aórtica.